TC de tórax
Descripción de hallazgos: Árbol traqueo-bronquial principal permeable. Moderado enfisema sin cambios. Retículo periférico de asociado a tenue vidrio esmerilado, de predominio basal, sin variaciones. No se observa condensación ni nódulos sospechosos. Granulomas calcififcados, sin cambios. Superficies pleurales sin alteraciones. No se observa derrame pleural ni pericárdico. Corazón y grandes vasos mediastínicos de trayecto normales. Dilatación de la aorta ascendente sin variaciones. No se observan linfonodos mediastínicos aumentados de tamaño. Resto sin cambios.
Impresión: Examen sin cambios significativos respecto a examen previo.